Hallazgos: En el territorio vascular pulmonar no se observan defectos de llene que sugieran tromboembolismo. El tronco de la arteria pulmonar mide 2,6 cm. y la relación ventrículo derecho- ventrículo izquierdo es menor de 1. En el parénquima pulmonar se observan múltiples nódulos y masas pulmonares que predominan en el hemitórax derecho especialmente en la región basal. Hay signos de invasión evidente de la aurícula izquierda, por una masa que se proyecta desde el parénquima pulmonar, que ocupa gran parte de la cavidad auricular y se insinúa en la válvula mitral. La aurícula derecha se observa comprimida por una de las masas que se ubica en la región anterior en el lóbulo medio. En el pulmón izquierdo han aparecido opacidades de relleno alveolar de distribución central, peribronco vascular que pueden corresponder a un compromiso infeccioso en evolución. En el pulmón derecho se observa atelectasia pasiva secundaria a la compresión por el derrame y por las masas visibles. Moderado derrame pleural bilateral.
Impresión: Examen negativo para tromboembolismo pulmonar. Metástasis pulmonares. Moderada compresión de la aurícula derecha. Invasión tumoral de aurícula izquierda con ocupación de gran parte de la cavidad de esta. Opacidades de relleno alveolar izquierdo que pueden corresponder a un compromiso infeccioso. Derrame pleural bilateral.